Tomografía computada de tórax

Hallazgos:
Trombo venoso no oclusivo en la confluencia yugulosubclavia derecha. Corazón aumentado de tamaño, lesiones hipodensas en pared anterior del VI. Calcificación severa de vasos coronarios. El tronco pulmonar mide 34 mm y la aorta ascendente 33 mm. Caja marcapasos en pared torácica superior derecha, electrodos en AD y VD. No observo linfoadenopatías hiliares, ni mediastínicas. Leve derrame pleural bilateral, no hay derrame pericárdico. La tráquea y los grandes bronquios son de calibre normal, permeables. Parénquima pulmonar de volumen y arquitectura conservados, opacidades hipoventilatorias en la región dorsal de ambos campos y atelectasia pasiva bibasal.

Impresión:
Trombosis venosa en la confluencia yugulosubclavia derecha. Derrame pleural leve, atelectasia pasiva asociada. Enfermedad coronaria, lesión isquémica de pared anterior del VI, no se puede precisar su temporalidad en este estudio. Signos de hipertensión pulmonar.